TC DE TÓRAX
DESCRIPCIÓN DE HALLAZGOS: Arbol tráqueo bronquial principal permeable. No se observa focos de condensación. Nódulos calcificados de 4 mm en los segmentos basales lateral y medial del lóbulo inferior derecho (imagen 122 y 127). Nódulo de 2 mm en el segmento ápico-posterior del lóbulo superior izquierdo (imagen 37). No se observa nódulos pulmonares sospechosos. Enfisema paraseptal leve en lóbulos superiores. Leve irregularidad de las superficies pleurales apicales. No se observa derrame pleural. Pericardio sin alteraciones. Grandes vasos mediastínicos de calibre y trayecto habituales. Calcificación parietal arco aórtico. Corazón de tamaño normal. No se observan linfonodos mediastínicos ni hiliares mayores a 10 mm. Esqueleto torácico sin lesiones traumáticas ni infiltrativas. Incidentalmente, se observa en la glándula suprarrenal derecha nódulo con contenido adiposo de 35 mm.
IMPRESIÓN DIAGNÓSTICA: Enfisema pulmonar leve. Ateromatosis aórtica. Nódulo suprarrenal derecho compatible con mielolipoma.